Hallazgos: Vía aérea central principal permeable. Múltiples nódulos sólidos, de distribución difusa, bilateral, algunos con pequeñas cavitaciones. En el lóbulo superior izquierdo se observa una condensación de aspecto neoplásico asociado a engrosamiento nodular de septos interlobulillares. No se observa derrame pleural ni neumotórax. No hay evidencias de infiltración de las estructuras vasculares. Vasos mediastínicos de trayecto y calibre conservado. Cámaras cardiacas de tamaño normal. Derrame pericárdico moderado. Adenopatías mediastínicos paratraqueales, paraaórticas e hiliares bilaterales de hasta 11mm. En los arcos costales 5to y 6to derechos, cuerpos vertebrales y pedículos D11, D12 y L1 se observan lesiones osteolíticas sugerentes de implantes secundarios.
Impresión: Condensación de aspecto neoplásico en el LSI. Extenso compromiso metastásico pulmonar parenquimatoso, linfangítico, mediastínico, pericárdico y óseo.